TC DE TÓRAX

HALLAZGOS:
Insuflación pulmonar adecuada. Persiste el nódulo en el segmento anterior del lóbulo superior izquierdo adyacente a los clips metálicos. Presenta una configuración algo tubular y ha aumentado discretamente de tamaño en relación a control previo (de 6,5 mm a 8 mm). No han aparecido nuevas lesiones pulmonares. El árbol traqueo bronquial principal se observa permeable. Los vasos mediastínicos no presentan alteraciones. Cámaras cardíacas de tamaño normal.